Tomografía computada de tórax
Hallazgos: Árbol traqueo-bronquial principal permeable. Engrosamiento y calcificación de la pared bronquial. Enfisema paraseptal en lóbulos superiores. No se observa focos de condensación. No se identifica nódulos pulmonares sospechosos. Atelectasias lineales bibasales. Atelectasia en banda en língula asociada a bronquiectasias por tracción, de aspecto cicatricial. No se observa derrame pleural. Imagen nodular pleural de 7 mm en lóbulo inferior izquierdo, sin cambios respecto a estudio previo. Corazón de tamaño normal. Calcificación de arterias coronarias, válvula aortica y anillo mitral. Leve cantidad de líquido pericárdico. Aorta elongada y tortuosa con calcificaciones parietales, así como de troncos supraaórticos. No se observa linfonodos mediastínicos aumentados de tamaño. Esqueleto torácico sin lesiones infiltrativas evidentes. Fracturas por aplastamiento multisegmentarias de cuerpos vertebrales dorsales y lumbares superiores. Secuelas de fracturas costales en pared torácica izquierda. Hernia hiatal paraesofágica con ascenso de fondo y cuerpo gástricos al tórax. Clips metálicos en hemiabdomen superior. Pequeño nódulo suprarrenal izquierdo con densidad del tejido adiposo (-23 UH) de 12 mm, sin cambios, posiblemente mielolipoma.
Impresión: Enfisema pulmonar leve. Atelectasia cicatricial en língula. Hernia hiatal. Ateromatosis calcificada coronaria y aórtica. Fracturas por aplastamiento vertebrales multisegmentarias.